Tomografía computada de tórax
Hallazgos: Disección aórtica tipo B con endoprótesis aórtica desde el arco aórtico y que, en control actual, se ha extendido por la aorta descendente, con término proximal al hiato diafragmático. Destaca moderada cantidad de gas y líquido con contenido hiperdenso periprotésico desde el nivel del arco aórtico hacia distal hasta la aorta infradiafragmática. No se observa la presencia de endoleaks en control actual. Los segmentos de la aorta descendente supradiafragmática presentan leve mayor calibre del lumen verdadero que en el estudio previo, con diámetros máximos distal a la prótesis de 41 x 33 mm. El lumen total no presenta variaciones significativas, actualmente mide 55 x 64 (antes 59 x 64 mm).. Marcada tortuosidad de la aorta torácica, con al menos dos segmentos que presentan ángulos de hasta 101° de convexidad izquierda y otro de 80° de convexidad derecha. El resto de la aorta torácica hacia distal presenta un flap de disección que se extiende hacia el abdomen. By pass carótido- subclavio izquierdo permeable. Recambio valvular aórtico con próstesis valvular mecánica. Medidas de la aorta: Segmento Medida (mm) Anillo valvular aórtico 30 x 31 Porción sinusal 39 x 39 x 43 Unión sino-tubular 38 x 37 Aorta ascendente proximal 42 x 41 Aorta ascendente distal 39 x 40 Arco aórtico transverso 44 x 44 Arco aórtico distal 47 x 46 Istmo 46 x 46 Aorta descendente (máximo) 64 x 55 Tronco de la arteria pulmonar de 32 mm de diámetro. Corazón de tamaño normal. Linfonodos mediastínicos de tamaño normal. Pericardio sin alteraciones. Derrame pleural laminar derecho. Árbol traqueo-bronquial principal permeable. No se observa imágenes de condensación ni nódulos sospechosos. Alambres de esternotomía en línea media, sin signos de fractura. Esqueleto torácico sin lesiones.
Impresión: Disección aórtica Stanford B tratada con endoprótesis, complicada con extensa colección hidroaérea periprotésica. Dilatación del tronco arterial pulmonar. Derrame pleural laminar derecho. Resto sin cambios significativos.